Informe de TC de tórax
Descripción de hallazgos: Aorta torácica de calibre y trayecto normal en todos sus segmentos torácico. Alcanza un calibre máximo de 28 mm a nivel de la aorta ascendente. No se observan trombos en el tronco pulmonar ni en sus ramas principales. Tronco de la arteria pulmonar de 29 mm de diámetro. Cámaras cardiacas de tamaño conservado, con relación VD/VI < 1. Restantes grandes vasos mediastínicos sin alteraciones. No se observan linfonodos mediastínicos ni axilares aumentados de tamaño. Superficies pleurales y pericardio sin alteraciones. Árbol traqueo-bronquial principal permeable. Pulmones sin imágenes de condensación ni nódulos sospechosos. Esqueleto torácico sin lesiones destructivas ni infiltrativas evidentes.
Impresión diagnóstica: Examen sin hallazgos patológicos.